Informe de TC de tórax
Hallazgos: Árbol traqueo-bronquial principal permeable. No se observa focos de condensación. Nódulo sólido de 7 mm en el segmento apical del lóbulo superior derecho (imagen 49) sin variaciones. No han aparecido otros nódulos. Engrosamientos pleuropulmonares apicales, inespecíficos y sin cambios. Corazón, pericardio y grandes vasos mediastínicos sin alteraciones. Linfonodos mediastínicos de tamaño conservado. No se observa lesiones óseas traumáticas ni destructivas. Cambios degenerativos vertebrales multisegmentarios. Lesiones hepáticas hipodensas, de aspecto quístico, sin cambios.
Impresión: Nódulo pulmonar del lóbulo superior derecho, estable. Resto sin variaciones.